Informe de TC de tórax
Descripción de hallazgos: Traquea y bronquios permeables y de calibre normal. Foco de consolidación pulmonar de distribución peribroncovascular y periférico en ambos lóbulos inferiores y el lóbulo superior izquierdo. Algunas de estas condensaciones adoptan morfología de patrón perilobular. En los lóbulos superiores se observan algunas opacidades peribroncovasculares y periféricas en vidrio esmerilado. No se visualiza derrame pleural. Superficies pleurales normales. Grandes vasos de configuración y calibre conservado. Placas calcificadas en la pared aórtica. Corazón de tamaño normal. Calcificación parcial del anillo de la válvula mitral. Linfonodos mediastínicos normales. Nódulo tiroideo en el istmo de 8 mm.
Impresión: Las alteraciones visualizadas en el parénquima pulmonar son compatibles con neumonia organizada. Ateromatosis aórtica. Nódulo tiroideo.